TC de tórax
Hallazgos: Tráquea y bronquios principales permeables y de calibre conservado. Condensación en ambos lóbulos inferiores en segmentos posteriores, asociado a leve derrame pleural. No es posible definir si corresponde solo a fenómeno atelectásico o a un compromiso infeccioso. No se observan nódulos pulmonares. Grandes vasos de configuración y calibre conservado. Corazón prominente. No se observan linfonodos hiliares o mediastínicos aumentados de tamaño.
Impresión diagnóstica: Condensación en el segmento posterior de ambos lóbulos inferiores, asociado a leve derrame pleural.